Informe de TC de tórax
Hallazgos: Árbol tráqueo-bronquial principal permeable. Grandes vasos mediastínicos de trayecto y calibre normal. Nódulo de 3,8 mm paracisural en el segmento superior del LII. Nódulo de 5,7 mm en el segmento basal posterior del LII. Nódulo de 5 mm en el segmento basal lateral del LII. No se observa derrame pleural. No se observa linfonodos mediastínicos aumentados de tamaño. Corazón de tamaño normal.
Impresión: Pequeños nódulos pulmonares de naturaleza indeterminada.